Tomografía computada de tórax
Antecedentes clínicos: CA de colon. Control nódulo en vidrio esmerilado y lesión quística periférica.
Hallazgos: El nódulo en vidrio esmerilado del lóbulo superior derecho (imagen 116) no ha variado. Mide aproximadamente 7 mm). La lesión quística periférica en el segmento basal anterior del lóbulo inferior derecho no ha aumentado de tamaño. El componente sólido nodular adyacente se ha transformado en una banda densa de aspecto cicatricial con tracción del tejido adiposo extrapleural . Grandes vasos mediastínicos de trayecto normal. Placas calcificadas en las paredes aórticas y vasos supraaórticos. Corazón de tamaño normal. Calcificaciones en arterias coronarias. En el segmento basal lateral del lóbulo inferior izquierdo se observa otro pequeño quiste de contenido aéreo con una banda densa residual adyacente.
Impresión diagnóstica: Control CA de colon. Nódulo en vidrio esmerilado del lóbulo superior derecho y formación quística periférica en el lóbulo inferior derecho, estables en tamaño. Disminución del componente sólido nodular de la lesión quística. Ateromatosis aórtica y coronaria.